TC de tórax

Hallazgos:
Leve dilatación bronquial cilíndrica basal bilateral. Parénquima: Resolución de la opacidad en vidrio esmerilado del LII. Persistencia de nódulos centrolobulillares con aspecto de árbol en brote en el segmento superior del lóbulo inferior izquierdo y en menor magnitud en el resto del parénquima. Pleura: Normal. Corazón de tamaño normal. Grandes vasos mediastínicos sin cambios. No se observan linfonodos mediastínicos aumentados de tamaño. Espondilosis dorsal multisegmentaria. Partes blandas de la pared: Sin hallazgos.

Impresión:
Resolución de la opacidad en vidrio esmerilado basal izquierdo. Persistencia de los signos de bronquiolitis infecciosa. Ateromatosis aorto-coronaria.